TC de tórax
Hallazgos: Tráquea y bronquios principales permeables. Engrosamiento de las paredes bronquiales . Bronquiectasias cilíndricas en los segmentos basales del lóbulo inferior izquierdo y leve dilatación bronquial en el lóbulo medio y lóbulo superior derecho. Se asocian algunas opacidades en vidrio esmerilado peribronquiales y nódulos centrolobulillares. Algunos nódulos centrolobulillares se observan agrupados en el segmento posterior del lóbulo superior derecho. Abundante contenido mucoso endoluminal en bronquios y bronquiectasias de los segmentos basales del lóbulo inferior izquierdo. No se observan focos de condensación ni nódulos sospechosos. Superficie pleural y pericardio sin alteraciones. Corazón de tamaño normal. Grandes vasos mediastínicos de trayecto y calibre normales. No se observan linfonodos mediastínicos aumentados de tamaño. Linfonodo axilar izquierdo calcificado. Esqueleto torácico sin lesiones traumáticas ni destructivas.
Impresión: Bronquiectasias cilíndricas basales izquierdas y en el lóbulo medio, en lóbulo inferior asociadas a impactaciones mucosas. Opacidades centrolobulillares de aspecto inflamatorio-infeccioso posiblemente crónico. Las opacidades centrolobulillares más abundantes y agrupadas en LSD pudieran representar un foco de bronquiolitis infecciosa actual.